Tomografía computada de tórax

Hallazgos:
Árbol traqueo-bronquial principal permeable. Atelectasia parcial de segmentos basales del lóbulo inferior izquierdo, con leve ascenso del hemidiafragma. No se identifica nódulos pulmonares sospechosos en el parénquima visible. Derrame pleural izquierdo de leve cuantía, asociado a leve engrosamiento pleural liso y realce parietal. Superficie pericárdica sin alteraciones. Corazón de tamaño normal. Grandes vasos mediastínicos de trayecto y calibre normales. Placas de ateroma calcificadas en arterias coronarias. No se observa linfonodos mediastínicos aumentados de tamaño. Linfonodos hiliares izquierdos levemente aumentados de tamaño, reactivos. Esqueleto torácico sin lesiones destructivas ni infiltrativas evidentes.

Impresión diagnóstica:
Derrame pleural izquierdo de aspecto exudativo de leve cuantía. Atelectasia parcial de segmentos basales del lóbulo inferior izquierdo. Ateromatosis coronaria.